Tomografía computada de tórax

Hallazgos:
Árbol tráqueo-bronquial principal de calibre conservado. Pulmones sin imágenes de condensación. Nódulo de 2 mm en el segmento apicoposterior del LSI, de morfología triangular. No se observa derrame pleural ni neumotórax. Linfonodos mediastínicos de tamaño normal. Grandes vasos mediastínicos de trayecto y calibre normales. Corazón de tamaño normal, sin derrame pericárdico.

Impresión:
Pequeño nódulo izquierdo de aspecto benigno.